Hallazgos:
Tráquea y bronquios principales permeables. No se observan focos de consolidación. Pequeña banda atelectásica basal izquierda. Algunas opacidades lineares subpleurales. No se observan nódulos pulmonares sospechosos. Pequeño nódulo basal derecho de 3 mm (imagen 264). Superficie pleural y pericárdica sin alteraciones. Grandes vasos mediastínicos de grosor y trayecto normales. Ateromatosis en aorta descendente, calcificadas. No se observan linfonodos aumentados de tamaño. Corazón de tamaño límite superior normal. Cambios degenerativos en columna dorsal, resto de esqueleto torácico sin evidencia de lesiones traumáticas ni que sugieran infiltración.

Impresión:
Pequeño nódulo basal derecho inespecífico. Ateromatosis aortica.